INFORME DE TC DE TÓRAX
HALLAZGOS: Aorta torácica de calibre y trayecto conservado. No se observa defectos de llene en el árbol arterial pulmonar principal compatibles con trombos. Tronco de la arteria pulmonar de 26 mm de diámetro. Cámaras cardiacas de tamaño conservado, con relación VD/VI < 1. Resto de grandes vasos mediastínicos sin alteraciones. Ateromatosis de vasos coronarios. Númerosos linfonodos paratraqueales altos, prevasculares anteriores, subaórticos y paratraqueal bajo derecho, que no superan los 10 mm de diámetro. Moderado derrame pericárdico, con densidad líquido. Leve derrame pulmonar derecha y moderado izquierda. Árbol traqueo-bronquial principal permeable. Atelectasias subsegmentarias del lóbulo inferior derecho y atelectasia del lóbulo inferior izquierdo. No se observa imágenes de condensación. Esqueleto torácico sin lesiones traumáticas ni infiltrativas evidentes. Nódulo hiperdenso en el polo inferior lóbulo tiroideo izquierdo Severos cambios degenerativos de articulación glenohumeral izquierda.
IMPRESIÓN: Examen sin evidencias de tromboembolismo pulmonar. Moderado derrame pericárdico. Numerosos linfonodos mediastínicos según lo descrito. Derrame pleural bilateral, más acentuado a izquierda. Nódulo tiroideo izquierdo. Ateromatosis coronaria.